Hallazgos: Tráquea y bronquios principales permeables. No se identifican focos de condensación. Imagen nodular poligonal y subpleural en segmento posterior del LID de 3mm (158) con aspecto de linfonodo intrapulmonar, sin cambios. No han aparecido nódulos pulmonares de aspecto sospechoso. No se observa derrame pleural. Corazón de tamaño normal. No se observa derrame pericardico. Grandes vasos mediastínicos de trayecto y calibre conservados. Algunas placas ateromatosas parietales no calcificadas en el arco aórtico y aorta descendente. Nódulos tiroideos bilaterales, sin cambios. Compromiso osteoblástico difuso de similares características que en estudio previo. No se observa fracturas. Reservorio de quimioterapia en la región pectoral izquierda, con catéter con extremo distal en VCS. Prótesis mamarias.
Impresión: Examen sin evidencia de diseminación torácica.